INFORME DE TC DE TÓRAX
HALLAZGOS: Árbol tráqueo-bronquial principal permeable. Grandes vasos mediastínicos de trayecto y calibre normal. Cateter venoso central con extremo en aurícula derecha. Pulmones moderadamente insuflados, sin imágenes de condensación ni nódulos. Leve derrame pleural bibasal asociado a atelectasias subsegmentarias y áreas en vidrio esmerilado que impresionan en contexto de hipo insuflación. No se observa linfonodos mediastínicos aumentados de tamaño. Corazón de tamaño normal.
IMPRESIÓN DIAGNÓSTICA: Derrame pleural bibasal, asociado a atelectasias subsegmentarias.